Hallazgos: Árbol tráqueo bronquial principal permeable. Bronquiectasias cilíndricas en ambos lóbulos inferiores. Area aplanada de opacidad en vidrio esmerilado de 8 mm. en el segmento ápico posterior izquierdo (imagen 40). No se observan imágenes de condensación. Atelectasia plana del lóbulo inferior a derecha. Superficies pleurales y pericardio sin alteraciones. Corazón de tamaño normal. Grandes vasos mediastínicos de trayecto y calibre normales. Dilatación aneurismática focal de la cara inferior del arco aórtico a nivel del ductus que mide 14 mm. Ateromatosis aórtica. No se observa linfonodos mediastínicos aumentados de tamaño. Esqueleto torácico sin lesiones traumáticas ni infiltrativas evidentes. Espondilosis dorsal. Como variante se observa costilla cervical bilateral, mayor a derecha.
Impresión: Opacidad aplanada en vidrio esmerilado en el LSI, probablemente benigna, se sugiere controlar con tomografía en un año. Bronquiectasias de ambos lóbulos inferiores. Ateromatosis aórtica, aneurisma del ductus. Costilla cervical bilateral.